Informe de TC de tórax

Descripción de hallazgos:
Extensa circulación colateral venosa en el mediastino secundario a trombosis de vena yugular izquierda y tronco braquiocefálico izquierdo. Corazón de tamaño normal. No se observan evidentes comunicaciones intracardíacas. Marcapasos con electrodos en aurícula y VD, este último la altura del tracto de salida del VD. Electrodo extracardíaco. Circulación pulmonar de aspecto normal. El tronco de la arteria pulmonar mide 25 mm. Aorta torácica de trayecto y calibre conservado sin placas de ateroma ni trombos. Troncos supraaórticos de calibre normal y permeables, sin engrosamientos parietales o trombos en su interior. Linfonodos hiliares y mediastínicos de tamaño normal. Tráquea y bronquios permeables, de calibre conservado. Parénquima pulmonar sin focos de condensación ni nódulos. No se observan signos de una malformación arteriovenosa. Superficies pleurales normales, sin derrame.

Impresión:
Trombosis de vena yugular izquierda y tronco braquiocefálico izquierdo. Extensa circulación colateral en el mediastino.